HALLAZGOS: Examen técnicamente adecuado, con buena opacificación de la arteria pulmonar y sus ramas. No se observan defectos de llene en el árbol arterial pulmonar compatibles con trombos, en especial los vistos en la tomografía previa actualmente no son visibles. Tronco de la arteria pulmonar de 25 mm de diámetro. Cámaras cardiacas de tamaño conservado, con relación VD/VI < 1. Grandes vasos mediastínicos permeables. Tenue ateromatosis aórtica y de vasos supraaórticos. No se observan linfonodos mediastínicos aumentados de tamaño. Superficies pleurales y pericardio sin alteraciones. Árbol traqueo-bronquial principal permeable. No se identifican imágenes de condensación ni nódulos pulmonares sospechosos mayores de 6 mm. Algunas bronquiectasias quísticas en el segmento posterior del lóbulo inferior derecho, sin cambios. Atelectasias subsegmentarias bibasales. Esqueleto torácico sin infiltrativas evidentes. Hernia hiatal por deslizamiento de 5 cm.
IMPRESIÓN: Examen sin evidencias de tromboembolismo pulmonar actual. Bronquiectasias en el lóbulo inferior derecho, sin cambios. Leve ateromatosis aórtica y de vasos supraaórticos. Hernia hiatal por deslizamiento.